Antecedentes clínicos: Pansinusitis, bronquiolitis. No se cuenta con exámenes previos.
Descripción de hallazgos: Vía aérea principal permeable, con algunas secreciones en bronquio fuente derecho. No se observa focos de condensación ni nódulos pulmonares sospechosos. No se observa derrame pleural. Grandes vasos mediastínicos de calibre normal. Corazón de tamaño normal, sin derrame pericárdico. No se observa adenopatías hiliares o mediastínicas. Esqueleto torácico sin lesiones destructivas. Pequeñas calcificaciones en la mama derecha. Disminución difusa de la densidad hepática, compatible con esteatosis.
Impresión: TC de tórax sin hallazgos de significado patológico específico.